Informe de TC de tórax

Antecedentes:
CA intraoral operado.

Hallazgos:
Tráquea y bronquios permeables, de calibre conservado. Pulmones hipoinsuflados, sin focos de condensación. Opacidades lineales de origen bronquial, de aspecto residual en el lóbulo superior derecho. Nódulo en relación a la cisura mayor derecha, de 6 mm, que estaba presente en el examen del año 2010. Aumento atenuación en la regiones basales, posiblemente secundario a hipoinsuflación. No se observa derrame pleural. Aorta torácica y arteria pulmonar de calibre conservado. Aterosclerosis aórtica. Ulcerada aterosclerótica en el cayado aórtico. Corazón de tamaño normal. No se observan adenopatías mediastínicas o hiliares. Estructura ósea sin lesiones.

Impresión diagnóstica:
Examen sin hallazgos sugerentes diseminación de su enfermedad del tórax. Aterosclerosis aórtica. Úlcera aterosclerótica en el cayado.